TC de tórax
Descripción de hallazgos: Vía aérea central principal permeable. No se identifican focos de condensación. Pequeñas opacidades peribroncovasculares centrales en segmento superior del lóbulo inferior derecho y otras más escasas en el segmento posterior del lóbulo superior derecho. Engrosamiento liso de los septos bilateral de aspecto congestivo. Moderado derrame pleural bilateral, con densidad líquida y sin signos de loculación. Se asocian atelectasias subsegmentarias bibasales. Pericardio fino, con leve cantidad de líquido. Corazón de tamaño normal. Calcificaciones coronarias. Pool vascular en cámaras cardíacas de menor densidad que la pared del miocardio. Grandes vasos mediastínicos de calibre normal. Placas calcificadas aórticas y en troncos supraaórticos. Abundantes calcificaciones en ramas visibles de la aorta abdominal. Adenopatía epipericárdicoa derecha de 8 mm, inespecífica. No identifico otros linfonodos mediastínicos aumentados de tamaño. Esqueleto torácico sin lesiones agresivas. Cambios degenerativos en columna dorsal. Cambios edematosos de las partes blandas de la pared abdominal posterolateral.
Impresión: Estudio hallazgos sugerentes de neumonía. Signos de congestión pulmonar. Escasas opacidades peribronquiales en parte del pulmón derecho que pueden congestivas, un origen inflamatorio infeccioso parece menos probable. Moderado derrame pleural bilateral. Ateromatosis aortocoronaria, de troncos supraaórticos y ramas abdominales. Signos tomográficos de anemia. Cambios edematosos de la pared abdominal.